Tomografía computada de tórax
Hallazgos: Árbol tráqueo-bronquial principal permeable. Grandes vasos mediastínicos de trayecto y calibre normal. Pulmones bien insuflados, sin imágenes de condensación. Nódulos pulmonares sólidos menores a 4 mm en el segmento lateral del lóbulo medio (imagen 86) y dos en el lóbulo superior izquierdo, (imágenes 60 y 67) No se observa derrame pleural. No se observa linfonodos mediastínicos aumentados de tamaño. Corazón de tamaño normal. Reservorio de quimioterapia sobreproyectado en hemitórax superior derecho con catéter con su extremo distal en vena cava superior. Se observa una imagen hipodensa adyacente al extremo distal del catéter que puede corresponder a un trombo. Espondilosis dorsal.
Impresión diagnóstica: Pequeños nódulos pulmonares bilaterales, de naturaleza indeterminada. Posible trombo asociado a catéter de quimioterapia.